TC de tórax

Hallazgos:
Vía aérea principal permeable. No se observan imágenes de condensación ni nódulos sospechosos. Atelectasias subsegmentarias medial del LM y lingular inferior. No identifica derrame pleural ni pericárdico. Corazón de tamaño aumentado, con signos de leve crecimiento de la aurícula izquierda. Calcificaciones coronarias. Grandes vasos mediastínicos permeables, de calibre normal. El tronco de la arteria pulmonar mide 25 mm. Ateromatosis aórtica. No se identifican linfonodos mediastínicos mayores de 10 mm. Linfonodos prevasculares, aortopulmonar e hiliares izquierdos calcificados. Pequeña adenopatía en cadena mamaria interna derecha de 5 mm. Esqueleto torácico sin lesiones traumáticas ni destructivas.

Impresión diagnóstica:
Examen sin evidencia de diseminación intratorácica. Pequeña adenopatía en cadena mamaria interna derecha, indeterminada.. Ateromatosis aortocoronaria.